Informe de TC de tórax
Descripción de hallazgos: Aorta torácica de calibre y trayecto normales en todos sus segmentos. No se observa hematomas parietales, cambios inflamatorios parietales ni flap de disección. En particular, no se identifica arterias bronquiales dilatadas. Tronco de la arteria pulmonar mide 24 mm. No se observa defectos de llene en ramas principales ni segmentarias compatibles con trombos. Corazón de tamaño normal. Linfonodos mediastínicos de tamaño normal. Superficies pleurales y pericardio sin alteraciones. Árbol traqueo-bronquial principal permeable, con secreciones en bronquio fuente derecho. No se observa dilataciones bronquiales. Pulmones sin imágenes de condensación ni nódulos sospechosos. Escasas opacidades micronodulares centrolobulillares periféricas en el lóbulo superior derecho y lóbulos inferiores, mayor a izquierda, inespecíficos, que pueden ser de origen inflamatorio de la vía aérea pequeña. No se observa adenopatías mediastínicas. Esqueleto torácico sin lesiones. Tiroides aumentada de tamaño forma difusa.
Impresión: Bocio leve.